Tomografía computada de tórax
Hallazgos: Árbol traqueobronquial principal permeable. Múltiples opacidades en vidrio esmerilado y focos de condensación de distribución periférica y algunos de morfología algo redondeada, asociado a áreas con engrosamiento septal con apariencia de empedrado, que comprometen todos los lóbulos pulmonares, de predominio en lóbulos inferiores. Atelectasias subsegmentarias bibasales. Superficie pleural y pericardio sin alteraciones. Corazón de tamaño normal. Grandes vasos mediastínicos de trayecto y calibre normal. No se identifican linfonodos mediastínicos mayores de 10 mm. No se observan lesiones óseas de aspecto agresivo. Marcapaso bicameral pectoral izquierdo, con extremos distales de sonda en aurícula y ventrículo derechos.
Impresión: Neumonía multifocal con patrón sugerente COVID-19.